Hallazgos:
Árbol tráqueo bronquial principal permeable. Nódulo pulmonar sólido de 7 mm en el segmento lateral del lóbulo medio (imagen 177, serie 1). Densidades reticulares intralobulillares, con leve predominio basal y subpleural, asociado a bronquiolectasias por tracción en lóbulos inferiores. Moderado enfisema centrolobulillar de predomino en lóbulos superiores. No se observa derrame pleural. Hernia diafragmática posterior izquierda con contenido adiposo. Corazón de tamaño normal. Grandes vasos mediastínicos de calibre normal, con elongación de la aorta y de los troncos supraaórticos. Extensa ateromatosis calcificada aortocoronaria y de troncos supraaórticos. No se observa linfonodos mediastínicos aumentados de tamaño. Cambios degenerativos vertebrales multisegmentarios, con acuñamiento anterior del cuerpo vertebral de T12. Dilatación esofágica y hernia hiatal. Pequeñas imágenes quísticas hepáticas.

Impresión:
Enfermedad pulmonar intersticial con elementos de fibrosis y escaso panal, asociada a enfisema pulmonar. Nódulo pulmonar izquierdo de naturaleza indeterminada. Extensa ateromatosis aortocoronaria calcificada. Dilatación esofágica y hernia hiatal. Hernia diafragmática posterior izquierda.